TC DE TÓRAX

HALLAZGOS:
Vía aérea principal permeable. Pequeño traqueocele en la región póstero-lateral derecha. Pulmón izquierdo de menor tamaño. Persiste engrosamiento pleural izquierdo asociado a leve derrame pleural, que ha aumentado levemente respecto a exámenes previos. Persiste imagen nodular parenquimatosa en el segmento lingular inferior sin cambios de tamaño, levemente heterogénea. Se han definido dos focos de ocupación del espacio aéreo en el LII alargados y periféricos asociado a atelectásicos en el lóbulo inferior izquierdo y uno en la base derecha de morfología nodular de 13 mm que medía 9 mm en el estudio anterior. Leve engrosamiento septal en el pulmón izquierdo. No se observa derrame pleural a derecha. Grandes vasos mediastínicos de calibre conservado, con placas de ateroma parietales aórticas parcialmente calcificadas. Circulación pulmonar normal, sin evidencias de TEP. Corazón sin cambios. Linfonodos mediastínicos de hasta 10 mm en la región paratraqueal inferior izquierda, sin variaciones.

IMPRESIÓN DIAGNÓSTICA:
Opacidad parenquimatosa nodular lingular persistente asociada a derrame pleural que ha aumentado levemente en los controles. Focos de ocupación del espacio aéreo en el LII y opacidad nodular basal derecha que han aumentado al comparar con exámenes previos. Ateromatosis cálcica aórtica.